Tomografía computada de tórax
Hallazgos: Arbol tráqueo bronquial principal permeable. Pulmones adecuadamente insuflados. No se observan imágenes de condensación. En el lóbulo inferior del pulmón derecho se identifican tres nódulos sólidos de hasta 4 mm. (imagen 83). Otros tres nódulos de base pleural de hasta 6 mm. se identifican los segmentos posteriores de ambos lóbulos inferiores, sugerentes de linfonodos. Superficies pleurales y pericardio sin alteraciones. Corazón de tamaño normal. Grandes vasos mediastínicos de calibre y trayecto normales. Adenopatías hiliares bilaterales, la mayor de ellas a derecha mide 14 mm., subcarinal de hasta 11 y sub-aórtica de 7 mm. Esqueleto torácico sin lesiones traumáticas ni destructivas.
Impresión diagnóstica: Adenopatías hiliares y mediastínicas no específicas. Nódulo sólido pulmonar derecho de 4 mm. de aspecto indeterminado.